HALLAZGOS: Hipoinsuflación pulmonar y artefacto de movimiento respiratorio, lo que limita la calidad estudio. Árbol traqueo bronquial principal permeable. Cambios postquirúrgicos de traqueostomía, con extremo distal de la cánula aproximadamente a 33mm de la carina. Se asocia leve neumomediastino anterior y enfisema de partes blandas en la región cervical baja. No se identifican focos de condensación ni nódulos sospechosos. Leve derrame pleural bilateral, algo mayor a izquierda, con atelectasias bibasales predominantemente de los segmentos posteriores de ambos lóbulos inferiores. Mínima cantidad de líquido pericárdico. Grandes vasos mediastínicos de calibre conservado. Corazón de tamaño normal. No se identifican linfonodos mediastínicas ni hiliares mayores de 10 mm. Catéter yugular derecho con extremo distal en vena cava superior. Esqueleto torácico sin lesiones de aspecto infiltrativo. En región axilar derecha, adyacente a la vena subclavia y profundo al plano muscular, se observa una imagen densa (44 UH) de 35 x 30 x 58 mm, que impresiona corresponder a un hematoma. Imágenes hipodensas hepáticas con el aspecto de quistes, de hasta 30 mm. Lesión nodular suprarrenal izquierda de 16 mm que no es posible caracterizar en este estudio no dirigido.
IMPRESIÓN DIAGNÓSTICA: Cambios postquirúrgicos de traqueostomía. Derrame pleural bilateral leve y atelectasias bibasales. Imagen en región axilar derecha, que posiblemente corresponda a un hematoma. Nódulo suprarrenal izquierdo, no caracterizable en este estudio.